TC de tórax
Hallazgos: Examen técnicamente adecuado, con buena opacificación de la arteria pulmonar y sus ramas. No se observan defectos de llene en el árbol arterial pulmonar compatibles con trombos. Tronco de la arteria pulmonar de 24 mm de diámetro. Cámaras cardiacas de tamaño conservado, con relación VD/VI < 1. Grandes vasos mediastínicos sin alteraciones. Ateromatosis del arco aórtico. Como variante anatómica se identifica el origen de la AC común izquierda del tronco braquiocefálico. No se observan linfonodos mediastínicos aumentados de tamaño. Superficies pleurales y pericardio sin alteraciones. Árbol traqueo-bronquial principal permeable. Pulmones adecuadamente insuflados, sin imágenes de condensación ni nódulos mayores de 6 mm. Bandas atelectásicas en el lóbulo medio, língula y ambos lóbulos inferiores. Esqueleto torácico sin lesiones. Espondilosis dorsal.
Impresión diagnóstica: Examen sin evidencias de tromboembolismo pulmonar.